Informe de TC de tórax
Hallazgos: Tráquea y bronquios principales permeables. Leve engrosamiento difuso de las paredes bronquiales de aspecto inflamatorio. Parénquima pulmonar bien insuflado, sin evidencia de enfermedad pulmonar difusa, atelectasias subsegmentarias en segmentos basales de lóbulos inferiores. Nódulo de 5 mm en segmento anterior del lóbulo superior derecho (imagen 119) que no ha variado desde tomografía del año 2014. Superficies pleurales, pericardio sin alteraciones. Aorta de arteria pulmonar de calibre normales, moderada calcificación de la aorta y coronaria. Corazón de tamaño normal. No hay adenopatías mediastínicas. No se observan masas en mediastino.
Impresión diagnóstica: Ateromatosis aortocoronaria. Nódulo pulmonar de comportamiento benigno (estable por más de 2 años).